TC DE TÓRAX

HALLAZGOS:
Árbol traqueo bronquial principal permeable. Han disminuido significativamente las opacidades de relleno alveolar y en vidrio esmerilado, persistiendo algunas tenues opacidades lineales y en vidrio esmerilado en el pulmón izquierdo y lóbulo medio. Moderado derrame pleural bilateral, en ambos con signos de encapsulación y componente intracisural, de mayor cuantía con respecto exámenes previos (incluso en TC de abdomen pelvis del 02-01-16). Atelectasias subsegmentarias bibasales. Corazón de tamaño normal. Pericardio sin alteraciones. Grandes vasos mediastínicos de calibre normal, con calcificaciones parietales aórticas. No se observa linfonodos mediastínicos mayores de 10 mm. Vía venosa central subclavia izquierda con extremo distal en vena cava superior.

IMPRESIÓN DIAGNÓSTICA:
Moderado derrame pleural bilateral loculado y de mayor cuantía al comparar con exámenes previos más recientes. Resolución casi completa del compromiso alveolar bilateral. Ateromatosis aórtica.